HALLAZGOS:
Tráquea y bronquios principales permeables y de calibre normal. No se observan bronquiectasias. No se visualizan focos de condensación ni nódulos. Pequeñas bandas lineales de aspecto atelectásico basal bilateral. Superficies pleurales normales. Grandes vasos de configuración y calibre conservado. Corazón de tamaño normal. Linfonodos hiliares y mediastínicos de tamaño normal. Timo aumentado de tamaño para la edad del paciente, lo que puede ser secundario a tratamiento. Lesión lítica del cuerpo vertebral dorsal superior sin aumento de partes blandas asociado más probablemente en el contexto de su patología de base.

IMPRESIÓN DIAGNÓSTICA:
Examen sin hallazgos significativos.